Tomografía computada de tórax
Hallazgos: Vía aérea principal permeable. Pulmones con múltiples focos de vidrio esmerilado en todos los lóbulos, predominantemente periféricos y, en menor medida, peribroncovasculares, asociados a algunos focos de relleno alveolar en el segmento posterior del lóbulo superior derecho. Atelectasias subsegmentarias en los lóbulos inferiores. No se identifican nódulos sospechosos. No se observa derrame pleural. Corazón de tamaño normal, sin derrame pericárdico. Mínima ateromatosis coronaria. Grandes vasos mediastínicos de calibre normal. No se aprecian linfonodos aumentados de tamaño. Esqueleto torácico sin lesiones traumáticas ni destructivas.
Impresión diagnóstica: Neumonía multifocal con patrón altamente sugerente de COVID-19. Mínima ateromatosis coronaria.